TC de tórax
Antecedentes clínicos: Síndrome decibelio. Neumonitis intersticial. Se compara con tomografía de marzo de 2017.
Descripción de hallazgos: Al comparar con estudio anterior han disminuido en número y extensión de las opacidades en vidrio esmerilado, sin embargo se han agregado algunas opacidades de condensación pequeñas periféricas y otras peribronquiales de morfología pseudonodular. Escasa dilatación bronquial. No se observa panalización. Estas alteraciones predominan en los lóbulos inferiores. No se observa engrosamiento de septos interlobulillares, quistes o nódulos. No se observa derrame pleural. Aorta torácica y arteria pulmonar sin cambios. Leve cantidad de líquido pericárdico. No se observan adenopatías hiliares o mediastínicas. Bocio nodular sin variaciones. Estructura ósea sin lesiones destructivas o infiltrativas. Hemangiomas vertebrales.
Impresión: Disminución del compromiso pulmonar en vidrio esmerilado al comparar con estudio previo. Aparición de pequeños focos de condensación peribronquiales y periféricos con aspecto de neumonía organizada en el contexto de enfermedad del colágeno